ANTECEDENTES CLÍNICOS: Neoplasia gástrica. Control. Se compara con tomografía 17 de junio de 2020.
HALLAZGOS: Vía aérea permeable. No se observan focos de condensación. En el lóbulo inferior izquierdo persiste un nódulo periférico de 5 mm sin cambios (imagen 207). Nódulo ovalado en el lóbulo inferior derecho, sin variaciones (imagen 169) Leve aumento de atenuación en vidrio esmerilado posterior bilateral levemente más destacado que en el estudio previo. No se observa derrame pleural. Corazón y grandes vasos sin cambios. Vía venosa en la vena cava superior. Oclusión de la arteria vertebral izquierda y del puente extra anatómico, sin variaciones. No se observan adenopatías mediastínicas. Nódulo tiroideo derecho. Estructura ósea sin lesiones.
IMPRESIÓN DIAGNÓSTICA: Examen sin evidencia de diseminación torácica. Pequeños nódulos pulmonares sin cambios.